Hallazgos: Aorta torácica de calibre conservado en todos sus segmentos, presenta moderada tortuosidad y angulación en aorta descendente distal. Prótesis endovascular con anclaje proximal a nivel del origen de la arteria subclavia izquierda y distal en aorta descendente aproximadamente a nivel de T8. No se observa extravasación del medio contraste periprotésico, seudoaneurismas ni imágenes de falso lumen. Restantes segmentos de la aorta torácica no muestran flap de disección, estenosis ni hematomas intramurales. Como variante anatómica arteria común izquierda se origina del tronco arterioso braquiocefálico, observándose ambas permeables, sin imágenes de disección ni hematomas intramurales. La arteria subclavia izquierda se encuentra parcialmente cubierta por la prótesis, identificando adecuado paso del contraste, posiblemente por flujo anterógrado. By-pass carótida común - subclavia izquierdas, permeable y de amplitud suficiente. Medidas de la aorta: Segmento Medida (mm) Anillo valvular aórtico 21 x 25 Porción sinusal 34 Unión sino-tubular 27 Aorta ascendente proximal 31 Aorta ascendente distal 34 Arco aórtico transverso 28 Arco aórtico distal 29 Istmo 29 Aorta descendente máximo 30 Aorta descendente distal 25 Aorta a nivel del diafragma 24 Tronco de la arteria pulmonar de 25 mm de diámetro. Corazón de tamaño normal. Calcificaciones en vasos coronarios. No se observan linfonodos mediastínicos mayores de 10 mm. Superficies pleurales y del pericardio sin alteraciones. Árbol traqueo-bronquial principal permeable. Pulmones sin imágenes de condensación ni nódulos sospechosos. Esqueleto torácico sin lesiones destructivas.
Impresión diagnóstica: Control de disección aórtica tratada con endoprótesis sin signos de complicación. By-pass carotídeo común izquierdo - arteria subclavia izquierdo permeable. Ateromatosis coronaria.